TC de tórax
Antecedentes: Convaleciente COVID-19. Obs TEP. Hallazgos Examen técnicamente adecuado, con buena opacificación de la arteria pulmonar y sus ramas. No se observa defectos de llene en el árbol arterial pulmonar compatibles con trombos. El tronco de la arteria pulmonar mide 28 mm de diámetro Cámaras cardiacas de tamaño conservado, con relación VD/VI <1. Aorta de calibre normal. No se observan linfonodos hiliares ni mediastínicos aumentados de tamaño Superficies pleurales y pericárdicas sin alteraciones. Árbol traqueo bronquial principal permeable Pulmones adecuadamente insuflados, sin imágenes de condensación pulmonar ni nódulos sospechosos. Pequeñas y escasas opacidades nodulares pequeñas en vidrio esmerilado bilaterales en todos los lóbulos. Espondilosis dorsal. No se observan lesiones óseas destructivas.
Impresión diagnóstica: Examen sin evidencia de tromboembolismo pulmonar. Tenue vidrio esmerilado bilateral, de aspecto inflamatorio, puede estar en contexto de la evolución de una neumonía viral.